Tomografía computada de tórax
Descripción de hallazgos: Árbol traqueo-bronquial principal permeable. Bandas atelectásicas basal izquierda y lingular. Pulmones adecuadamente insuflados, sin imágenes de condensación ni nódulos sospechosos. Osificaciones dendritiformes focales en el segmento basal anteromedial del lóbulo inferior izquierdo, inespecíficas. Superficies pleurales y pericardio sin alteraciones. Corazón de tamaño normal. Ateromatosis calcificada aortica, de vasos supraaórticos y coronarias. Grandes vasos mediastínicos de trayecto y calibre normales. No se observa linfonodos mediastínicos aumentados de tamaño. Esqueleto torácico sin lesiones traumáticas ni infiltrativas evidentes. Espondilosis multisegmentaria. Tiroides con aumento difuso de tamaño.
Impresión: Ateromatosis calcificada aortica, de vasos supraaórticos y coronaria. Bocio.